TC de tórax

Hallazgos:
Vía aérea principal permeable, con algunas secreciones en el bronquio fuente izquierdo. Tubo traqueal a 25 mm de la carina. Focos de condensación y atelectasia parcial de los lóbulos inferiores, mayor a derecha. Extensas opacidades en vidrio esmerilado pulmonares bilaterales, mayores en los lóbulos superiores, asociadas a áreas de engrosamiento septal y algunos focos nodulares de relleno alveolar. Imagen nodular mal definida de 8 mm en el segmento apical de LSD. Derrame pleural laminar derecho y leve a izquierda. Grandes vasos mediastínicos permeables y de calibre conservado. Corazón de tamaño normal. Linfonodos mediastínicos de tamaño normal. Catéteres centrales bilaterales, con extremos en aurícula derecha. Severa cantidad de líquido libre peritoneal. Esqueleto torácico sin lesiones destructivas.

Impresión diagnóstica:
Compromiso alveolar multifocal según lo descrito, posiblemente de naturaleza inflamatoria - infecciosa, concordante con diagnóstico de referencia. Derrame pleural laminar derecho y leve izquierdo. Ascitis.